Hallazgos:
Árbol tráqueo-bronquial principal de permeable. Opacidades lineales de aspecto atelectásico en los lóbulos inferiores y en el segmento lingular inferior. Han aparecido múltiples nódulos pulmonares bilaterales, de distribución al azar, la mayoría en el pulmón derecho, destacando el de mayor tamaño de 5 mm en el segmento medial del lóbulo medio (imagen 218). No se observa focos de condensación. No se observa derrame pleural ni neumotórax. La silueta cardíaca se observa aumentada de tamaño respecto de estudio previo en la cual es de tamaño normal. No se observa derrame pericárdico. Grandes vasos mediastínicos de calibre y trayecto normales. Reservorio subcutáneo en pared torácica superior izquierda, con extremo distal del catéter en vena innominada izquierda. No se observa linfonodos hiliares ni mediastínicos aumentados de tamaño. Esqueleto torácico sin evidencias de lesión traumática ni destructiva.

Impresión:
Control de cáncer de colon, con aparición de múltiples nódulos pulmonares bilaterales, compatibles con metástasis. Atelectasias subsegmentarias basales bilaterales. Aumento de tamaño cardíaco.